TC de tórax
Hallazgos: Árbol tráqueo-bronquial principal permeable. Grandes vasos mediastínicos de trayecto y calibre normal. Pulmones bien insuflados, sin imágenes de condensación. Pequeño nódulo calcificado menor de 3 mm en segmento lateral del lóbulo medio. Enfisema paraseptal y centroacinar de predominio en lóbulos superiores. No se observa derrame pleural. Placas pleurales bilaterales de distribución parcheada. No se observa linfonodos mediastínicos mayores de 10 mm. Corazón de tamaño normal.
Impresión: Enfisema paraseptal y centroacinar. Nódulo calcificado de aspecto benigno. Placas pleurales bilaterales con aspecto de enfermedad pleural relacionada al asbesto.